Informe de TC de tórax
Hallazgos: Árbol traqueo-bronquial principal permeable. Leves cambios post actínicos en el lóbulo superior izquierdo, sin variaciones. El nódulo del segmento basal posterior del lóbulo inferior derecho ha disminuido de tamaño, de 9 a 6 mm y un pequeño nódulo del segmento basal anteromedial del lóbulo inferior izquierdo ha disminuido de 3 a 2 mm. Los restantes nódulos pulmonares antes descritos no presentan variaciones. No se observa derrame pleural. Persisten tenues opacidades nodulares en relación a las cisuras derechas. Corazón de tamaño normal. Leve cantidad de líquido pericárdico. Grandes vasos mediastínicos de trayecto y calibre normales. Placas de ateroma parcialmente calcificadas aórticas y en troncos supraaórticos. No se observa linfonodos mediastínicos aumentados de tamaño. Linfonodo mamario interno derecho de 6 mm, inespecífico. Nódulo axilar derecho de contorno lobulado, de 21 x 16 mm, sin cambios. Cambios postratamiento en regiones mamarias y pared torácica. Pequeñas calcificaciones mamarias izquierdas. Esclerosis difusa del cuerpo vertebral L1 y parcial del cuerpo vertebral T12.
Impresión: Nódulos pulmonares bilaterales, dos de ellos de menor tamaño que en examen previo. Resto del estudio sin cambios significativos.